TC de tórax
Hallazgos: Derrame pleural de cuantía importante a derecha y laminar a izquierda. Fenómenos de atelectasia pasiva en el lóbulo inferior derecho secundario al derrame pleural. Derrame pericárdico de cuantía moderada. Cámaras cardíacas aumentadas de tamaño. Calcificaciones parietales aórticas. Calcificaciones en arterias coronarias. El tronco de la arteria pulmonar se observa de calibre en el límite normal superior. Algunos linfonodos en mediastino medio discretamente aumentado de tamaño. No observo defecto de llene sugerente de trombo en ramas de la arteria pulmonar.